Descripción de hallazgos: Examen técnicamente limitado por artefacto de movimiento de la paciente, en este contexto: Tubo de traqueostomía a 5 cm de la carina. Tráquea y bronquios fuentes principales permeables. Secreciones en la traquea. No se observa evidentes lesiones. Pulmones bien insuflados presentan numerosas áreas en vidrio esmerilado y consolidación que coalescen en todos los lóbulos y tienen similar distribución que en examen anterior. Actualmente son más densas e irregulares. Ha disminuido la imagen en relación a los troncos supraaórticos observada en examen previo. Derrame pleural bilateral sin cambios significativos No observo neumotórax. Corazón de tamaño normal. No se observan linfonodos mediastínicos aumentados de tamaño. Catéter venoso en vena cava inferior. Sonda enteral, con extremo distal adosado a abdomen. Grandes vasos de calibre y trayecto conservado.
Impresión: Los hallazgos descritos a nivel del parénquima pulmonar sugieren una hemorragia alveolar. Derrame pleural bilateral de similar cuantía que en examen previo. Ateromatosis aórtica.